TC de tórax
Hallazgos: Árbol traqueo bronquial principal permeable. Cambios fibrosos en el pulmón derecho adyacente a la superficie pleural y de la pared torácica sin cambios. Lesión osteolítica en arco posterolateral de la séptima costilla derecha, asociada a componente de partes blandas mal delimitado que se extiende al plano muscular de la pared torácica adyacente, con área de condensación y fibrosis pulmonar, sin cambios significativos. También hay compromiso osteolítico de los arcos costales contiguos. Se ha hecho evidente leve derrame pleural a derecha. No se identifica otras áreas de condensación ni nódulos pulmonares sospechosos. Persiste patrón reticular intralobulillar periférico de predominio basal posterior, sin cambios. Leve enfisema paraseptal. Grandes vasos mediastínicos de calibre y trayecto normales. Placas de ateroma calcificadas aórticas. Corazón de tamaño normal. No se observa derrame pericárdico. Nódulo retrocrural derecho ha aumentado de tamaño, mide 31 x 18 mm (previo 27 x 14 mm). Los nódulos paravertebrales derechos también han aumentado de tamaño, miden hasta 12 x 27 mm (previo 25 x 12 mm). Fracturas desde la 5 hasta 9ª costilla derecha, sin cambios.
Impresión: Lesión lítica costal derecha, con componente de partes blandas en pared torácica y cambios fibrosos post actínicos del parénquima pulmonar adyacente, sin cambiossignificativos. Aumento de tamaño de los nódulos retrocrural y paravertebrales derechos. Derrame pleural derecho leve, no evidente en examen previo. Signos de enfermedad pulmonar intersticial, sin cambios con estudio previo. Leve enfisema pulmonar. Fracturas costales derechas. Ateromatosis cálcica aórtica.